TC de tórax
Hallazgos: Se contrasta en forma adecuada la arteria pulmonar. Imagen de trombo parcialmente obstructivo en ramas segmentarias y subsegmentaria del lóbulo medio y ramas subsegmentarias del lobulo inferior izquierdo. Tronco de la arteria pulmonar de calibre normal. Relación VD/VI menor a 1. Árbol tráqueo-bronquial principal permeable. Grandes vasos mediastínicos de trayecto y calibre normal. Pulmones bien insuflados, sin sombras de condensación ni nódulos. No se observa derrame pleural. No se observa linfonodos mediastínicos aumentados de tamaño. Corazón de tamaño normal.
Impresión diagnóstica: Tromboembolismo pulmonar segmentario y subsegmentario bilateral, sin signos de sugerentes de sobrecarga ventricular derecha.